Informe de TC de tórax
Hallazgos: Árbol tráqueo-bronquial principal permeable. Grandes vasos mediastínicos de trayecto y calibre normal. Pulmones bien insuflados, sin imágenes de condensación. Nódulos subpleurales en el lóbulo medio de 2 y 3 mm. Nódulo subpleural de 4mm en lóbulo inferior derecho. No se observa derrame pleural. No se observa linfonodos mediastínicos aumentados de tamaño. Corazón de tamaño normal. Bocio heterogéneo con hipervascularización, lóbulo derecho 33mm x 13mm, lóbulo izquierdo 30mm x 13mm. Probable tiroiditis.
Impresión diagnóstica: Nódulos pequeños subpleurales de naturaleza mas probablemente benignos. Bocio, probable tiroiditis.